Informe de TC de tórax
Hallazgos: Árbol traqueo bronquial principal permeable. No hay focos de condensación, presenta un nódulo sólido de 4 mm ubicado en segmento apical del lóbulo superior derecho. Superficies pleurales y pericárdicas sin alteraciones. No hay derrame pleural. Silueta cardiaca de tamaño dentro de rangos normales. Aorta y tronco de la arteria pulmonar de calibre normal. La rama derecha de la arteria pulmonar se observa de calibre mayor que lo habitual (30 mm). Ateromatosis cálcica en el cayado de la aorta y arterias coronarias. No se observan adenopatías mediastínicas mayores a 10 mm. Esqueleto óseo con algunas alteraciones degenerativas en vértebras dorsales
Impresión diagnóstica: Nódulo pulmonar en lóbulo superior derecho de naturaleza indeterminada. Ateromatosis aórtica coronaria con calcificaciones. Dilatación de la rama derecha de la arteria pulmonar